DESCRIPCIÓN DE HALLAZGOS:
El árbol tráqueo bronquial principal es permeable. En el parénquima pulmonar no hay nódulos ni masas sospechosas. No hay derrame pleural ni pericárdico. En el mediastino no hay adenopatías. Arteria pulmonar permeable, aumentada de calibre, alcanzando 3 cm. Corazón de tamaño normal. No hay alteraciones del pericardio. Persisten las imágenes escleróticas vertebrales costales en el esternón y cabeza humeral derecha.

IMPRESIÓN:
Control de neoplasia de próstata, lesiones óseas blásticas sin variación.